TC de tórax

Hallazgos:
Se observa marcada disminución del componente de atenuación en vidrio esmerilado difuso de ambos pulmones. El compromiso retricular intralobulillar con elementos sugerentes de fibrosis no ha variado. No han aparecido focos de condensación. El quiste pulmonar del lóbulo superior derecho continua midiendo 28 mm de diámetro mayor y se encuentra sin cambios. Aorta torácica y troncos arteriales supra-aórticos de calibre normales. Tronco de arteria pulmonar dilatado. Existe extensa ateromatosis cálcica de paredes aórticas y en ambas arterias coronarias. Corazón de tamaño normal. Derrame pericárdico de moderada cuantía. No se observan adenopatías mediastínicas mayores a 10 mm.

Impresión diagnóstica:
Enfermedad pulmonar intersticial difusa, con disminución del componente en vidrio esmerilado y estabilidad del componente de fibrosis. Ateromatosis cálcica aórtica y de arterias coronarias. Derrame pericárdico moderado.